Tomografía computada de tórax
Hallazgos: Árbol tráqueo-bronquial principal permeable. Imágenes nodulares agrupadas de aspecto serpingioso del segmento lingular inferior del LSI, a la que confluyen una rama de 3 mm de la arteria pulmonar y una rama de 1 mm colateral transpelural de la frénica izquierda. Otra imagen similar a nivel de segmento singular superior entre una rama de 2 mm. de AP y una colateral sistémica de la LIMA de menos de 1 mm. No se identifican imágenes de condensación ni nódulos mayores de 3 mm. No se observa derrame pleural. No se observa linfonodos mediastínicos aumentados de tamaño. Grandes vasos mediastínicos de trayecto y calibre normal. En particular, el diámetro del tronco de la arteria pulmonar es de 23 mm. Arteria bronquial derecha de calibre aumentado a 3 mm. Bronquial izquierda de calibre normal. No hay imagen de TEP crónico ni agudo. Corazón de tamaño normal. Costilla cervical bilateral, mayor a izquierda, como variante anatómica.
Impresión: Dos pequeñas malformaciones vasculares en el LSI compatibles con conexiones arterioarteriales sistemicopulmonares. Dilatación de la arteria bronquial derecha. Costillas cervicales.